Tomografía computada de tórax

Descripción de hallazgos:
Leve artefacto de movimiento respiratorio. Vía aérea central permeable. No se observa imágenes de condensación. No se observa derrame pleural. Aorta ascendente de calibre normal. Dilatación sacular de la aorta descendente proximal lateral, en relación a la cual se observa una estructura vascular de 3 mm de diámetro que parece comunicar con el tronco de la arteria pulmonar. Aumento de tamaño del ventrículo izquierdo, a 53 mm. No se observa linfonodos mediastínicos aumentados de tamaño. En situación retroaortica izquierda hay una imagen ovalada con densidad de liquido, que podría corresponder a dilatación focal del ducto torácico.

Impresión:
Imagen sugerente de ductus arterioso persistente, se sugiere estudiar dirigidamente. Leve dilatación ventricular izquierda.